Hallazgos:
Se obtiene contraste adecuado de la arteria pulmonar y sus ramas. No se observa defectos de llene sugerentes de trombo. Tronco de la arteria pulmonar de calibre normal. Camaras cardiacas de tamaño normal. Ascenso de la cupula frenica derecha, con finas bandas atelectasicas en el parénquima pulmonar adyacente. Placa pleural calcificada en el sector basal posterior del hemitórax izquierdo y en la cupula frenica ipsilateral. Árbol tráqueo-bronquial principal permeable. Grandes vasos mediastínicos de trayecto y calibre normal. Pulmones bien insuflados, sin sombras de condensación ni nódulos. En la porción visible del riñón derecho se identifica tres imágenes nodulares de densidad calcica, el mayor de 6 mm.

Impresión diagnóstica:
Examen negativo para tromboembolismo pulmonar. Placas pleurales calcificados, posiblemente por enfermedad pleural relacionada al asbesto. Ascenso de la cupula diafragmatica derecha ¿paralisis frenica?